Hallazgos: Examen técnicamente adecuado, con buena opacificación de la arteria pulmonar y sus ramas. No se observan defectos de llene en el árbol arterial pulmonar compatibles con trombos. Tronco de la arteria pulmonar de 32 mm de diámetro. Cámaras cardíacas de tamaño conservado, con relación VD/VI < 1. Ateromatosis aórtica y de arterias coronarias. No se observan linfonodos mediastínicos aumentados de tamaño. Superficies pleurales y pericardio sin alteraciones. Árbol traqueo-bronquial principal permeable. Engrosamiento bronquial leve. Tenue patrón de atenuación en mosaico. Pulmones sin imágenes de condensación. Banda parenquimatosa densa en lóbulo medio. Nódulo de 4 mm en lóbulo superior izquierdo (imagen 77) Ascenso diafragmático izquierdo. Esqueleto torácico sin lesiones traumáticas ni infiltrativas evidentes. En los imágenes disponibles del abdomen superior se observa calcificación de la pared vesicular.
Impresión: Examen sin evidencias de tromboembolismo pulmonar. Signos de hipertensión pulmonar. Patrón de atenuación en mosaico sospechoso de cambios obstructivos de la vía aérea. Ateromatosis aórtica y de arterias coronarias. Ascenso diafragmático izquierdo. Vesícula en porcelana. Nódulo pulmonar indeterminado.